Descripción de hallazgos: Tráquea y bronquios principales permeables. Pulmones bien insuflados. No se observan focos de condensación pulmonar. Nódulo de 4 mm en el segmento basal lateral del LID (Imagen 188). Nódulo sólido de 3 mm segmento basal lateral del LII (Imagen 184). No se observan otros nódulos pulmonares mayores de 3 mm. Mínimo enfisema centrolobulillar en lóbulo superior derecho. Superficie pleural y pericárdica sin alteraciones relevantes. Grandes vasos mediastínicos de trayecto y calibre normales. Ateromatosis aortica. No se observan linfonodos mediastínicos ni hiliares mayores de 10 mm. Espondilosis dorsal.
Impresión: Pequeños nódulos pulmonares inespecíficos.